HALLAZGOS:
Árbol tráqueo-bronquial principal permeable. Grandes vasos mediastínicos de trayecto y calibre normal. En ambos campos pulmonares se identifica densidades reticulares de distribución predominantemente perifericas y basales, con bronquiectasias y bronquiolectasias por tracción. Se observa respeto parcial del seno costofrenico posterior del lobulo inferior izquierdo. En el lobulo superior izquierdo (segmento anterior y língula) se observa compromiso también central, con dilatacion de bronquios lobares y segmentarios. Escasa panalizacion. No se observa derrame pleural. Linfonodos mediastínicos aumentados de tamaño. Adenopatías mediastinicas calcificadas de aspecto inespecifico. Corazón de tamaño normal.

IMPRESIÓN DIAGNÓSTICA:
Enfermedad pulmonar difusa con fibrosis avanzada. Lo más probable es que corresponda a una UIP, no pudiendo descartar otras entidades como alveolitis extrínseca en etapa avanzada.